TC DE TÓRAX

HALLAZGOS:
Examen técnicamente adecuado, con buena opacificación de la arteria pulmonar y sus ramas. No se observan defectos de llene en el árbol arterial pulmonar compatibles con trombos. Tronco de la arteria pulmonar dilatado, mide hasta 38 mm de diámetro. Leve dilatación de ramas arteriales en los lóbulos superiores. Cámaras cardiacas de tamaño conservado, con relación VD/VI < 1. Grandes vasos mediastínicos sin alteraciones. No se observan linfonodos mediastínicos aumentados de tamaño. Superficies pleurales y pericardio sin alteraciones. Árbol traqueo-bronquial principal permeable. Pulmones adecuadamente insuflados, sin imágenes de condensación ni nódulos. Finas bandas atelectásicas basales posteriores y de la língula. Espondilosis dorsal. No se observa lesiones óseas destructivas. Leve dilatación del esófago.

IMPRESIÓN DIAGNÓSTICA:
Examen sin evidencias de tromboembolia pulmonar. Dilatación del tronco de la arteria pulmonar lo que puede traducir hipertensión pulmonar.